Tomografía computada de tórax
Antecedentes clínicos de enfermedad pulmonar intersticial. Artritis reumatoidea. No se cuenta con tomografías previas. Hallazgos. Tráquea y bronquios de calibre normal, permeables. Engrosamiento intersticial reticular periférico con bronquiectasias y bronquiolectasias por tracción, de distribución heterogénea, sin claro gradiente craneocaudal. No hay evidencias de lesiones nodulares pulmonares ni áreas de condensación. No se observa derrame pleural. Corazón de tamaño normal. Calcificación en plano valvular aórtico y mitral. Calcificación en arterias coronarias. Dilatación de la arteria pulmonar de 32 mm. Aorta de calibre normal, con placas de ateroma calcificadas. No se identifica adenopatías en mediastino. Hernia del hiato por deslizamiento. Cambios degenerativos de la columna dorsal. Fractura con colapso del cuerpo vertebral de T12 y leve compromiso del muro posterior. Tendinopatía cálcica del supraespinoso en hombro izquierdo. Fractura subcondral y esclerosis en cabeza humeral izquierda.
Impresión diagnóstica: Enfermedad pulmonar intersticial difusa fibrosante, posiblemente por enfermedad de base. Leve dilatación de la arteria pulmonar. Ateromatosis aortocoronaria. Fractura del cuerpo vertebral de T12 con compromiso muro posterior. Fractura subcondral de cabeza humeral izquierda. Pequeña hernia hiatal.